Descripción de hallazgos:
Árbol traqueo- bronquial permeable. Engrosamiento bronquial difuso, con algunos tapones mucosos subsegmentarios en el lóbulo inferior derecho, de menor magnitud. Atelectasia subsegmentarias bibasales, de menor magnitud que en estudio previo. No se identifica foco de condensación, derrame pleural ni nódulos sospechosos. Menor densidad del parénquima del lóbulo medio y lóbulo inferior derecho, con menor número de estructuras vasculares. Corazón de tamaño normal. Calcificaciones de la válvula aórtica. No se identifica derrame pericárdico. Grandes vasos mediastínicos de trayecto y calibre normales. Algunas placas ateromatosas en el arco aórtico parcialmente calcificadas. Han disminuido considerablemente en tamaño y número las adenopatías cervicales inferiores, axilares, mediastínicas e hiliares. En el presente control persiste sólo una adenopatía retrotraqueal inferior de 10 mm de diámetro menor. Pequeña hernia hiatal por deslizamiento. No se observa lesiones óseas destructivas.

Impresión:
Menor compromiso adenopático, persistiendo sólo una adenopatía retrotraqueal. Algunos signos de bronquiolitis constrictiva del lóbulo medio y lóbulo inferior derecho, de menor cuantía del estudio previo. Pequeña hernia hiatal. Resto del estudio sin cambios significativos.